Informe de TC de tórax
Hallazgos: Árbol traqueobronquial principal permeable. Pulmones sin imágenes de condensación. Nódulo pulmonar en vidrio esmerilado en el segmento posterior del lóbulo superior derecho. Opacidad focal alargada subpleural de 6 mm en el segmento superior del lóbulo inferior derecho, de aspecto no agresivo. No se observa derrame pleural. Grandes vasos mediastínicos de calibre y trayecto normales, con escasas placas de ateroma parietales aórticas calcificadas. No se observan linfonodos mediastínicos aumentados de tamaño. Tiroides aumentada de tamaño a expensas del lóbulo derecho con algunos nódulos hipodensos. Reservorio en pared torácica anterior derecha con catéter con extremo en vena cava superior. Esqueleto torácico sin alteraciones.
Impresión: Pequeño nódulo pulmonar derecho en vidrio esmerilado. Bocio nodular. Ateromatosis aórtica leve.